TC de tórax

Descripción de hallazgos:
Árbol tráqueo-bronquial principal permeable, sin imágenes endoluminales. Grandes vasos mediastínicos de trayecto y calibre normal. Pulmón derecho con atelectasia de los segmentos basales posteriores. Neumotórax izquierdo con reexpansión parcial del lobulo superior. Derrame pleural basal izquierdo con atelectasia y condensación del lóbulo inferior izquierdo, con densidad similar al agua. No se observa linfonodos mediastínicos aumentados de tamaño. Corazón de tamaño normal. Fracturas de arcos laterales de 2° a 6° costillas izquierdas, y arcos posteriores de las 8° y 10°. Tubo pleural en lóbulo superior izquierdo. Sonda enteral en esófago con extremo hacia el abdomen. Enfisema de partes blandas de pared torácica inferior izquierda.

Impresión diagnóstica:
Hidroneumotórax izquierdo con reexpansión parcial del lóbulo superior izquierdo. Atelectasia y condensacion lóbulo inferior izquierdo Fracturas costales izquierdas múltiples.